TC DE TÓRAX
HALLAZGOS: Examen técnicamente adecuado. Aorta de calibre normal. No se observan signos de disección ni hematoma. No se observan defectos de llene en el árbol arterial pulmonar compatibles con trombos. Vasos mediastínicos de trayecto y calibre normales. Cámaras cardiacas de tamaño conservado. No se observan linfonodos mediastínicos aumentados de tamaño. Superficies pleurales y pericardio sin alteraciones. Árbol traqueo-bronquial principal permeable. Pulmones adecuadamente insuflados, sin imágenes de condensación ni nódulos. Esqueleto torácico sin lesiones.
IMPRESIÓN DIAGNÓSTICA: Examen sin hallazgos de significado patologico.